DESCRIPCIÓN DE HALLAZGOS:
Vía aérea principal permeable. No se observan focos de condensación ni nódulos sospechosos. Bandas atelectásicas en las bases pulmonares. Superficies pleurales y pericardio sin alteraciones. Grandes vasos mediastínicos de calibre conservado. Corazón de tamaño normal. No se observa linfonodos mediastínicos mayores de 10 mm. Secuelas de fractura esternal en tercio inferior del cuerpo y en arcos anteriores de costillas derechas e izquierdas superiores. Barras y tornillos de fijación y secuela de fractura en cuerpo vertebral dorsal bajo. Muy pequeña hernia hiatal por deslizamiento. Cálculo parcialmente calcificado en el lumen vesicular. Algunos divertículos en colon transverso, sin signos de complicación.

IMPRESIÓN:
Secuelas de fracturas esternal, costales y dorsal baja. Colelitiasis.